Tomografía computada de tórax
Hallazgos: Vía aérea principal permeable. No se observa focos de condensación ni nódulos sospechosos. Nódulo sólido subpleural basal lateral derecho de 4 mm sin cambios (imagen 160). Superficies pleurales sin alteraciones. Corazón de tamaño normal. Calcificaciones coronarias y en plano valvular mitral. Pericardio fino. Tronco de la arteria pulmonar mide 29 mm. Aorta de calibre conservado con placas de ateroma en pared de arco y aorta descendente y origen de subclavia izquierda. No se observa linfonodos mediastínicos aumentados de tamaño. Nódulo hipodenso tiroideo derecho de 13 mm de mayor tamaño. Esqueleto torácico sin lesiones de aspecto agresivo.
Impresión: Sin evidencia de diseminación torácica. Nódulo tiroideo derecho de mayor tamaño. Resto sin cambios significativos que consignar.